TC de tórax
Hallazgos: Examen técnicamente adecuado, con buena opacificación de la arteria pulmonar y sus ramas. Defectos de llene en bifurcación de ramas arteriales para los segmentos basales anterior y lateral del lóbulo inferior derecho, en el segmento basal posterior y otro en el segmento basal lateral del lóbulo inferior izquierdo, compatibles con trombos. Tronco de la arteria pulmonar mide 24 mm de diámetro. Cámaras cardiacas de tamaño conservado, con relación VD/VI < 1. Grandes vasos mediastínicos sin alteraciones. No se observan linfonodos mediastínicos aumentados de tamaño. Superficies pleurales y pericardio sin alteraciones. Árbol traqueo-bronquial principal permeable. Pulmones adecuadamente insuflados, sin imágenes de condensación ni nódulos. Esqueleto torácico sin lesiones traumáticas ni infiltrativas evidentes.
Impresión: Tromboembolismo pulmonar de aspecto agudo segmentario bilateral, sin signos tomográficos de sobrecarga ventricular derecha.